Tomografía computada de tórax
Hallazgos: Árbol tráqueo-bronquial principal de calibre normal y permeable. Pulmones regularmente insuflados, sin condensación. Tres nódulos, el mayor de 3mm, en la periferia del segmentos superior de la língula. Dos nódulos de hasta 2mm en el segmento medial del lóbulo medio. Dos nódulos de hasta 2mm en el segmento posterior del lóbulo superior derecho. No hay derrame pleural ni neumotórax. Aorta toráxica, troncos arteriales supra aórticos y arteria pulmonar de calibre normales y permeables. Placas de ateroma calcificadas en arco aórtico, aorta descendente, vasos supra aórticos y arterias coronarias. Corazón de tamaño normal, sin derrame pericardico. No se observa linfonodos mediastínicos mayores a 10 mm. En ventana ósea se observa fractura del arco anterior de la 5° costilla izquierda. Existe un tenue resalte de la cortical externa en los arcos anteriores de costillas 4 y 6° a izquierda y arcos anteriores de la 5° a la 9° costilla a derecha. Catéter venoso central con extremo distal en aurícula derecha.
Impresión: Nódulos pulmonares de naturaleza indeterminada. Fractura del arco anterior de la 5° costilla izquierda. Tenues resaltes de la cortical externa en costillas 4° y 6° izquierda y 5° a 9° a derecha que podrían corresponder a otros focos de fracturas.